TOMOGRAFÍA COMPUTADA DE TÓRAX
HALLAZGOS: Adecuado contraste de la arteria pulmonar y sus ramas, no se identifica defectos de llenado que sugieran trombos. Tronco arterial pulmonar de calibre normal. Corazón de tamaño normal. Leve derrame pericárdico. Calcificaciones en arterias coronarias. Aorta torácica de calibre normal. Pequeñas calcificaciones en el tronco arterial braquiocefálico derecho. No se observaron adenopatías ni derrame pleural. Pequeña calcificación subpleural basal posterior izquierda. Vía aérea principal permeable. No se observaron focos de condensación ni nódulos de carácter sospechoso. Leve enfisema pulmonar paraseptal. Sin evidencia de lesiones óseas destructivas. Hepatoesplenomegalia.
IMPRESIÓN: Sin evidencia tromboembolismo pulmonar. Ateromatosis coronaria. Enfisema pulmonar. Leve derrame pericárdico.